TC DE TÓRAX
HALLAZGOS: Examen técnicamente adecuado, con buena opacificación de la arteria pulmonar y sus ramas. No se observan defectos de llene endovasculares en el árbol arterial pulmonar compatibles con trombos. Tronco de la arteria pulmonar de 27 mm de diámetro. Relación VD/VI < 1. Ambos valores en rango normal. Vasos supra aórticos elongados, sin defectos de llene. Linfonodos mediastínicos de tamaño normal. Corazón de tamaño normal. Atelectasias basales posteriores bilaterales con derrame pleural laminar a derecha. Árbol traqueo-bronquial principal permeable. Esqueleto torácico sin lesiones.
IMPRESIÓN DIAGNÓSTICA: Examen sin evidencias de tromboembolismo pulmonar. Atelectasias basales posteriores bilaterales con derrame pleural laminar a derecha.